Informe de TC de tórax
Descripción de hallazgos: Se obtiene adecuada representación de la arteria pulmonar, ramas principales, segmentarias, no demostrándose defectos de llene de localización central sugerentes de trombos. Tronco de arteria pulmonar de calibre normal ( 25 mm ). Corazón levemente aumentado de tamaño, sin signos de sobrecarga ventricular derecha (relación ventrículo derecho / izquierdo menor a 1). No se observa derrame pericárdico. Aorta torácica de trayecto y calibre conservado, con extensas placas ateromatosas calcificadas parietales. Tráquea y bronquios fuentes de calibre normal, permeables. No se identifican linfonodos mediastínicos ni hiliares aumentados de tamaño. Volúmenes pulmonares conservados. Imágenes de aspecto cicatricial visibles en ambos vértices pulmonares y atelectasias subsegmentarias en ambas bases pulmonares. No hay signos de derrame pleural ni neumotórax.
Impresión diagnóstica: Extensa ateromatosis aórtica.